Informe de TC de tórax
Hallazgos: Vía aérea principal permeable. No se observa focos de condensación ni nódulos de carácter sospechoso. No se observa derrame pleural. Imágenes hiperdensas de aspecto residual en la superficie pleural izquierda, con algunas adherencias pleuroparenquimatosas basales. Grandes vasos mediastínicos permeables y de calibre normal. Corazón de tamaño normal, no se observa derrame pericárdico. Tampoco se observa colecciones mediastínicas, adenopatías ni neumomediastino. Acentuada incurvación escoliótica de columna dorsolumbar de convexidad derecha, con deformidad de los elementos posteriores de los cuerpos vertebrales dorsales medios e inferiores. Atrofia de la musculatura paravertebral dorsal.